TC de tórax

Descripción de hallazgos:
Tráquea y bronquios permeables, de calibre normal. Parénquima pulmonar de parénquima estructura conservada. Bandas atelectásicas basales. No se observan nódulos pulmonares sospechosos. No se observa derrame pleural. Grandes vasos de trayecto y calibre conservado. Corazón de tamaño normal. Pericardio sin alteraciones. Linfonodos hiliares y mediastínicos normales. Cambios degenerativos de columna dorsal.

Impresión:
Examen sin evidencias de diseminación secundaria en el tórax.